TC de tórax

Descripción de hallazgos:
Vía aérea principal permeable. Tubo traqueal en posición alta. Secreciones en el bronquio fuente izquierdo. Derrame pleural bilateral moderado, con densidad de agua, mayor a izquierda, a este lado ha aparecido un contorno algo convexo en el segmento superior del lóbulo inferior. Atelectasia parcial de los lóbulos inferiores. No se observa focos de condensación. Existe sin cambios la opacidad nodular focal peribroncovascular del segmento superior del lóbulo inferior derecho, mide 28 mm. Engrosamiento septal micronodular en lóbulo medio y lóbulo inferior derecho. Tiroides aumentada de tamaño, con un nódulo hipodenso izquierdo. Grandes vasos mediastínicos permeables, aumento de calibre de la arteria pulmonar, mide 33 mm. Corazón de tamaño normal, leve cantidad líquido pericárdico. No se observaron adenopatías. En el hilio derecho destaca un tejido con densidad partes blandas rodeando las estructuras broncovasculares, especialmente del lóbulo inferior. Sin lesiones óseas de carácter agresivo.

Impresión diagnóstica:
Derrame pleural bilateral moderado, mayor a izquierda, este último en vías de organización. Engrosamiento intersticial micronodular del pulmón derecho, considerar linfangitis carcinomatosa. Nódulo pulmonar del lóbulo inferior derecho, de naturaleza indeterminada. Ateromatosis aórtica. Dilatación de la arteria pulmonar. Nódulo tiroideo izquierdo.